Tomografía computada de tórax
Hallazgos: Adecuado contraste de arteria pulmonar y ramas principales. No se observa defectos de llene sugerentes de trombos. El tronco de la arteria pulmonar es de calibre normal, mide aproximadamente 22 mm. Corazón de tamaño conservado, con una relación VD/VI menor a 1. Aorta torácica de calibre conservado, con algunas placas de ateromas parietales parcialmente calcificadas. Linfonodos mediastínicos levemente aumentados de tamaño. Vía aérea principal permeable. Opacidades pulmonares bilaterales en vidrio esmerilado de distribución en parche, de predominio peribroncovascular, con mayor compromiso de las regiones pulmonares medias y superiores, asociadas a bronquiectasias y bronquiolectasias por tracción y tenues densidades nodulares centrolobulillares bilaterales de predominio en los lóbulos superiores. No se observa panalización. Patrón de atenuación en mosaico del parénquima pulmonar bilateral. Imágenes quísticas pulmonares bilaterales, la mayor en el segmento apicoposterior del lóbulo superior izquierdo de aproximadamente 45 mm. Nódulo pulmonar subpleural en el segmento apicoposterior del lóbulo superior izquierdo de 6 mm. No se observa derrame pleural ni neumotórax.
Impresión: Examen sin evidencias de tromboembolismo pulmonar. Enfermedad pulmonar difusa con elementos de fibrosis, de patrón inconsistente con UIP. Considerar entre las posibilidades diagnósticas neumonitis por hipersensibilidad. Nódulo pulmonar izquierdo de naturaleza indeterminada. Ateromatosis cálcica aórtica.